TOMOGRAFÍA COMPUTADA DE TÓRAX

HALLAZGOS:
Examen limitado por artefactos de movimiento. Se logra adecuada opacificación de la arteria pulmonar y sus ramas. Tronco de la arteria pulmonar de calibre normal (2,3 cm). No se observan imágenes endoluminales sugerentes de trombosis de la arteria pulmonar y sus ramas. Árbol traqueo-bronquial principal permeable, la traquea mide 27 mm de diámetro transverso, Bronquio fuente derecho 19 mm y bronquio fuente izquierdo de 18 mm. Tubo traqueal bien posicionado. Atelectasia cicatricial y bronquiectasias quísticas del lóbulo superior derecho. Todo el campo pulmonar izquierdo y el lóbulo inferior derecho se observan áreas con atenuación en vidrio esmerilado, con algunos focos de franca condensación. Algunas bulas en el segmento lateral del lóbulo medio derecho de hasta 2 cm. Bronquiectasias del lóbulo medio, segmento anterior del lóbulo superior derecho asociada a imágenes de impactación mucosa distal. Aumento de calibre de las arterias bronquiales. Imágenes reticulares parcheadas en campo pulmonar izquierdo, sugerentes de áreas de fibrosis. Derrame pleural moderado izquierdo. Corazón de tamaño normal, relación ventrículo derecho-ventrículo izquierdo menor a uno. Se observan adenopatías paratraqueales, subcarinales y en ventana aortopulmonar de hasta 2 cm de eje mayor. Línea venosa central derecha con extremo distal en vena cava superior. Catéter de Swan Ganz con extremo distal ubicado en rama derecha de la arteria pulmonar. Sonda nasoenteral en esófago con extremo distal dirigido hacia el abdomen.

IMPRESIÓN:
Examen negativo para TEP. Extensas áreas bilaterales de vidrio esmerilado y focos de relleno alveolar en el contexto de un proceso infeccioso. Aumento de calibre de traquea y bronquios principales asociado a bronquiectasias. Hallazgos sugerentes de alteración difusa de la vía aérea, bronquiectasias e hipertrofia secundaria de las arterias bronquiales. Moderado derrame pleural izquierdo.